Tomografía computada de tórax

Hallazgos:
Tráquea y árbol bronquial principal permeable. No se observan focos de condensación. Los nódulos pulmonares que se controlan no han variado significativamente de tamaño ni han aparecido otros nódulos. Enfisema pulmonar paraseptal y centrolobulillar leve. Atelectasias lineales en ambos lóbulos inferiores, mayor a izquierda, sin cambios. No se observa derrame pleural ni neumotórax. Corazón de tamaño normal, no se observa derrame pericárdico. Grandes vasos mediastínicos de trayecto y calibre normal. Calcificaciones en los velos de la válvula aórtica. Ateromatosis calcificada del arco aórtico, vasos supraaórticos y aorta descendente. Dilatación de arterias bronquiales Hernia hiatal. No se observa linfonodos mediastínicos aumentados de tamaño. Nódulos tiroideos bilaterales. No se observaron adenopatías. Espondilosis dorsal. No se observa lesiones óseas de aspecto agresivo. Reservorio de quimioterapia subcutáneo pectoral izquierdo con extremo de catéter en vena innominada.

Impresión diagnóstica:
Examen sin cambios significativos.